TC DE TÓRAX

HALLAZGOS:
Traquea y bronquios permeables, de calibre conservado. Signos de enfermedad pulmonar intersticial caracterizado por opacidades lineales e interfases irregulares de predominio periférico asociado a bronquiectasias por tracción. A este patrón se agrega un extenso compromiso en vidrio esmerilado bilateral y difuso, con engrosamiento intra-lobulillar que le dan aspecto de “crazy paving”. Pequeño foco de relleno alveolar en los lóbulos superiores, periféricos. No se observa derrame pleural. Grandes vasos del mediastino de trayecto y calibre normal. Placa de calcio en la pared aórtica. Corazón de tamaño normal. Pericardio sin alteraciones. Linfonodos hiliares y mediastínicos levemente aumentados de tamaño. No se observan adenopatías supraclaviculares o axilares. No se observa lesiones óseas destructivas.

IMPRESIÓN DIAGNÓSTICA:
Signos de enfermedad pulmonar intersticial fibrosa. Extenso compromiso en vidrio esmerilado bilateral que sugiere un compromiso infeccioso, en cuyo origen etiológico su sugiere considerar Pneumocystis Jiroveci. El diagnóstico diferencial eventual es una exacerbación de su enfermedad intersticial.